Hallazgos: Tráquea y bronquios principales permeables. Pulmones insuflados, sin imágenes de condensación, masas o nódulos sospechosos. Como variante se ve un lóbulo de la acigos. No hay signos de enfermedad pulmonar intersticial. Corazón y vasos del mediastino de calibre y trayecto normales. No observo derrame pleural ni pericárdico. Cambios post quirúrgicos de transplante, no observo calcificación de las arterias coronarias. Aorta torácica de calibre normal, con escasa calcificación del arco.
Impresión: Discreta ateromatosis del arco aortico.